Informe de TC de tórax
Hallazgos: Árbol traqueo-bronquial principal permeable. No se observa focos de condensación ni nódulos sospechosos. Nódulos subpleurales y cisurales bilaterales sólidos agrupados de hasta 5 mm, de predominio en lóbulos superiores. Imágenes aisladas de enfisema paraseptal. Tenues micronódulos centrolobulillares mal definidos en lóbulos superiores, de predominio periférico, posiblemente bronquiolitis respiratoria en relación con hábito tabáquico. Discreto engrosamiento septal liso en la base pulmonar derecha, menor que en examen previo. No se observa engrosamiento ni derrame pleural. Tampoco hay neumotórax. Corazón de tamaño normal. Leve derrame pericárdico. Grandes vasos mediastínicos de trayecto y calibre conservados. Adenopatías mediastínicas prevasculares, paraaórticas, paratraqueales inferiores derechas y subcarinales de hasta 17 mm, con algunas áreas calcificadas. También hay algunas adenopatías calcificadas hiliares bilaterales. Esqueleto torácico sin evidencia lesiones óseas traumáticas ni destructivas.
Impresión: Los nódulos subpleurales y las adenopatías calcificadas hiliares y mediastínicas bilaterales son compatibles con silicosis. Leve derrame pericárdico. Leve engrosamiento septal basal derecho, en regresión, que puede traducir edema. Mínimo enfisema pulmonar.